Tomografía computada de tórax

Antecedentes clínicos:
Tumor testicular. Fibrosis pulmonar secundaria a Bleomicina. No se cuenta con exámenes previos.

Hallazgos:
Árbol traqueobronquial principal permeable. Pulmones disminuidos de volumen, especialmente con disminución del lóbulo inferior derecho. Compromiso pulmonar difuso en vidrio del esmerilado y reticular de predominio periférico y posterior, mayor a derecha, asociado a bronquiectasias por tracción, bandas parenquimatosas y septos engrosados, con algunas zonas de respeto subpleural. No se identifica panal ni gradiente ápico - basal. Foco de vidrio esmerilado peribroncovascular en el lóbulo superior derecho. No se observa focos de condensación. Nódulos calcificados en lóbulo medio, benignos. No se identifica nódulos sospechosos. Corazón de tamaño normal. Grandes vasos mediastínicos de trayecto y calibre normales. No se identifica adenopatías mediastínicas ni hiliares. No se observa lesiones óseas en el tórax. Pequeño nódulo tiroideo derecho, mide 3 mm.

Impresión:
Examen sin evidencia de diseminación torácica. Enfermedad pulmonar difusa fibrosante, con patrón inconsistente con UIP, concordante con diagnóstico de referencia. Foco de vidrio esmerilado en el lóbulo superior derecho, que puede ser de origen inflamatorio sobreagregado. Pequeño nódulo tiroideo derecho.